HALLAZGOS:
Tráquea y bronquios permeables, de calibre conservado. Opacidades lineales irregulares, periféricas en el lóbulo superior izquierdo asociado a banda parenquimatosa, de aspecto post actínico. No se observan focos de condensación ni nódulos sospechosos. Banda atelectásica basal izquierda. Superficies pleurales normales, sin derrame. Grandes vasos del mediastino de trayecto y calibre normal. Vía venosa con extremo en tronco braquiocefálico izquierdo. No se observan signos de trombosis. Corazón de tamaño normal. No se observan linfonodos mediastínicos e hiliares aumentados de tamaño. No se observan adenopatías supraclaviculares y/o axilares. No se identifican lesiones óseas. Engrosamiento cutáneo en la mama izquierda.

IMPRESIÓN:
Examen sin hallazgos sugerentes de diseminación de su enfermedad del tórax. Cambios post-actínicos periféricos en el LSI.